Descripción de hallazgos:
Árbol traqueo bronquial principal permeable, con secreciones a nivel de la tráquea y bronquio fuente izquierdo. Enfisema paraseptal bilateral, y en menor medida, centroacinar bilateral, de mayor expresión en el campo pulmonar derecho. No identifico imágenes de condensación. No se observa nódulos sospechosos. No se identifica derrame pleural. Corazón de tamaño aumentado. Pericardio sin alteraciones. Calcificaciones en arterias coronarias. Grandes vasos mediastínicos de trayecto conservado. El tronco de la arteria pulmonar mide 29 mm, dentro de límites normales. La aorta ascendente mide 48 mm, de calibre aumentado. Placas de ateroma en vasos supraaórticos, cayado aórtico y aorta torácica descendente. No se identifica adenopatías mediastínicas . Lesiones escleróticas, a nivel del margen anterior del cuerpo de L1, T10, T7 y T4 y en arcos costales, los que presentan secuelas de fracturas en distintas etapa de consolidación. Gran hernia hiatal paraesofágica, por la cual protruye al tórax contenido adiposo, parte de colon transverso y todo el estómago, el cual se encuentra en disposición órgano axial. Glándula tiroides aumentada de tamaño en forma difusa.

Impresión:
Gran hernia hiatal, con estómago en cavidad torácica, de disposición órgano - axial. Enfisema pulmonar. Dilatación de la aorta ascendente. Lesiones escleróticas en cuerpos vertebrales y arcos costales, sugerentes de implantes secundarios. Ateromatosis aórtica, coronaria y de vasos supraaórticos.